Descripción de hallazgos:
Traqueostomía sin cambios. Parénquima pulmonar sin nuevos focos de condensación. Se retira el tubo de drenaje pleural. Persiste el leve derrame pleural derecho con algunos pequeños lóculos y escasas burbujas en su interior. Derrame pleural izquierdo moderado, sin signos de loculación y asociado a atelectasias del campo pulmonar izquierdo. No se observa neumotórax Corazón y pericardio sin cambios. Catéter venoso central izquierdo con extremo distal en vena cava superior. Esófago torácico con sonda de alimentación en su interior, sin cambios. No se han imágenes que sugieran solución de continuidad parietal o burbujas aéreas adyacentes. Ha disminuido discretamente de tamaño la colección paraesofágica inferior derecha, ya no identificando gas en su espesor. Franca disminución del enfisema de partes blandas toracoabdominal derecho y de la colección supraclavicular derecha. Drenajes mediastínicos sin cambios. Resto del estudio sin nuevos hallazgos.